TC de tórax

Hallazgos:
Dilatación de la aorta torácica ascendente con unión seno tubular no reconocible. Aorta distal de emergencia los supraaórticos impresiona de calibre conservado. Escasas placas ateromatosas calcificadas en arco aórtico, distal al origen de la arteria de los vasos supraaórticos. No se reconocen placas calcificadas en aorta ascendente. Válvula aórtica tricuspídea, sin calcificaciones. Las medidas de la aorta son: Anillo aórtico: 31 x 25 mm Porción sinusal: 48 mm. Unión sino tubular: No reconocible. Aorta ascendente proximal: 54 mm. Aorta ascendente distal: 42 mm. Arco aórtico: 31 mm. Istmo aórtico: 25 mm. Aorta torácica descendente: 28 mm El tronco de la arteria pulmonar mide 30 mm. Vasos supraaórticos de calibre normal. Corazón de tamaño aumentado. Distancia mínima borde posterior del esternón- aurícula derecha de 3 mm. Extensas calcificaciones en vasos coronarios, destacando en tronco izquierdo y origen de la arteria DA placas mixtas que determinan estenosis mayor a un 50 y 70% respectivamente. Árbol tráqueo bronquial principal permeable. Engrosamiento bronquial difuso. No se observan imágenes de condensación. Leve enfisema centrolobulillar. Opacidades reticulares subpleurales bilaterales de predominio en bases, asociado a vidrio esmerilado y algunas bronquiolectasias por tracción, de similar distribución. Bronquiectasias en língula, lóbulo medio y lóbulos inferiores. No se observan elementos de panalización. Pericardio sin alteraciones. No se observa derrame pleural. No se identifican nódulos pulmonares mayores 5 mm. No se observa linfonodos mediastínicos mayores de 10 mm. Esqueleto torácico sin lesiones destructivas evidentes. Cambios degenerativos en columna dorsal.

Impresión:
Dilatación aneurismática de la aorta ascendente. Mínima ateromatosis aórtica. Enfermedad coronaria ateromatosa, con placas en tronco izquierdo y origen de la DA que impresionan significativas por este método estudio. Signos de enfermedad pulmonar intersticial. Leve enfisema pulmonar.